TC de tórax
Hallazgos: Árbol traqueobronquial principal permeable. No se observan imágenes de condensación. Pequeño nódulo pulmonar de 3 mm subpleural en segmento basal posterior izquierdo. Opacidades nodulares subpleurales de hasta 7 mm y finas opacidades lineales bibasales en los segmentos posteriores de ambos lóbulos inferiores, posiblemente por decúbito. Nódulo pulmonar derecho poligonal y adosado de 3 mm (imagen 136), con el aspecto de linfonodo intrapulmonar. Pericardio sin alteraciones. No se observa derrame pleural. Corazón de tamaño normal. Calcificaciones en vasos coronarios. Grandes vasos mediastínicos de calibre y trayecto conservado. Placas calcificadas aórticas y en plano valvular aórtico. Linfonodos mediastínicos de tamaño normal. Linfonodo retroesternal de 7 mm. Esqueleto torácico sin evidencia de lesión destructiva o infiltrativa. Pequeña hernia hiatal por deslizamiento.
Impresión: Pequeño nódulo sólido pulmonar basal izquierdo, indeterminado. Ateromatosis aortocoronaria. Hernia hiatal.